Descripción de hallazgos: Tráquea y bronquios principales permeables, ha aumentado engrosamiento difuso de las paredes bronquiales. Los nódulos descritos en lóbulo superior derecho persisten, de similar tamaño, identificando en la actualidad dos nódulos, uno de 2 mm. en el segmento apical y otro de 4 mm. en el segmento anterior de este lóbulo pulmonar, también hay una pequeña opacidad alargada en el plano cisural menor, de similar tamaño que en estudio previo. No se observa derrame pleural. No hay signos de enfermedad pulmonar intersticial. Leve enfisema pulmonar de distribución paraseptal y centro acinar, de predominio en lóbulos superiores, sin variación. En el mediastino no se observa adenopatías. Aorta y arteria pulmonar de calibre normal. Corazón de tamaño normal, no hay alteraciones pericárdicas.
Impresión: Control de tratamiento, pequeños nódulos pulmonares estables. Mínimo enfisema pulmonar.